Informe de TC de tórax
Hallazgos. Tráquea y bronquios de calibre normal, permeables. No se identifica lesiones nodulares pulmonares sospechosas ni áreas de condensación. Pequeño nódulo de 3 mm en el segmento basal posterior del lóbulo inferior izquierdo, inespecífico (imagen 233). Banda atelectásica en lóbulo superior izquierdo. No hay evidencias de derrame pleural. Corazón de tamaño normal. Arteria pulmonar de calibre conservado. Aorta de calibre y trayecto normales. No se identifica adenopatías en mediastino ni axilares. No se identifica lesiones óseas destructivas. Cambios degenerativos de la columna dorsal. Nódulo tiroideo izquierdo hipodenso de 7 mm
Impresión: Nódulo tiroideo izquierdo.